TC DE TÓRAX
DESCRIPCIÓN DE HALLAZGOS: Tubo de traqueostomía con extremo distal situado a 46 mm de la carina. Árbol traqueo-bronquial principal permeable, persiste en ocupación por contenido de aspecto mucoso endotraquial. Persisten condensaciones nodulares bilaterales, de discreto menor tamaño que en estudio previo, y algunos con tendencia a la cavitación, por ejemplo el ubicado en el segmento anterior del lóbulo superior derecho (imagen 122). Disminución de las atelectasias subsegmentarias bibasales, con resolución a derecha. Escaso enfisema pulmonar paraseptal izquierdo, sin cambios. Ya no se observa derrame pleural. Corazón de tamaño normal, con relación VD/VI menor a 1. No se observa derrame pericárdico. La arteria pulmonar mide 22 mm de diámetro. Grandes vasos mediastínicos sin cambios. Incidentalmente se identifica un defecto de llene que expande el vaso para los segmentos basales posterior y lateral del lóbulo inferior derecho. Catéteres venosos izquierdos con extremo distal en aurícula derecha. No se observan linfonodos mediastínicos aumentados de tamaño. Esqueleto torácico sin lesiones.
IMPRESIÓN: Signos de tromboembolismo pulmonar segmentario basal derecho de aspecto agudo, sin evidencias de sobrecarga ventricular. Disminución de tamaño y tendencia a la cavitación de los nódulos pulmonares bilaterales descritos en estudio previo. Resolución del derrame pleural bilateral laminar. Atelectasias subsegmentarias basales izquierdas de menor tamaño.